Hallazgos:
Vía aérea principal permeable. Extensas opacidades en vidrio esmerilado y de relleno alveolar pulmonares bilaterales, de predominio central y distribución en parche. No se observa neumotórax ni derrame pleural. Grandes vasos mediastínicos de calibre normal. Corazón de tamaño normal. Algunos linfonodos mediastínicos e hiliares menores de 10 mm.

Impresión:
Extenso compromiso alveolar bilateral según lo descrito que impresiona de naturaleza infecciosa, compatible con diagnóstico de referencia.